TC de tórax

Hallazgos:
Tráquea y bronquios permeables y de calibre normal. Enfisema pulmonar de predominio centrolobulillar mayor en las regiones medias y superiores de ambos pulmones. Nódulo de 3 mm en el lóbulo superior derecho. Nódulo de 3 mm en el segmento ápico-posterior del lóbulo superior izquierdo. No se observan focos de condensación. Superficies pleurales normales. Grandes vasos de configuración y calibre conservado. Ateromatosis aórtica y de arterias coronarias. Corazón de tamaño normal. No se observan linfonodos hiliares o mediastínicos aumentados de tamaño.

Impresión:
Enfisema pulmonar. Pequeños nódulos pulmonares de naturaleza indeterminada. Ateromatosis aórtica y de arterias coronarias.